Descripción de hallazgos:
Árbol traqueo-bronquial principal permeable. Pequeñas imágenes nodulares en la pared traqueal y bronquio fuente izquierdo que posiblemente representan acumulos de secreciones adheridas. Atelectasia cicatricial del segmento apicoposterior del LSI, con bronquiectasias saculares agrupadas, con contenido cálcico. Bronquiectasias cilíndricas y varicosas en ambos lóbulos inferiores, lóbulo medio y língula. Engrosamiento de las paredes bronquiales. Bandas atelectásicas basales izquierdas. Opacidades centrolobulillares en vidrio esmerilado mal definidas que predominan en LSD y base derecha. No se observan focos de condensación. Superficies pleurales y pericardio sin alteraciones. Corazón de tamaño normal. Ateromatosis aórtica y coronaria. Grandes vasos mediastínicos de trayecto y calibre normales. Linfonodos paratraqueal inferior derecho y subaórtico de hasta 10 mm. Esqueleto torácico sin lesiones traumáticas ni infiltrativas evidentes. Imagen nodular probablemente quística de 19 mm en el riñón izquierdo. Divertículos colónicos sin evidencias de complicación.

Impresión:
Enfermedad de la vía aérea caracterizada por bronquiectasias, engrosamiento parietal y densidades centrolobulillares. Atelectasia cicatricial del segmento apicoposterior del LSI. Ateromatosis aórtica y coronaria